TC de tórax

Hallazgos:
Tráquea y bronquios fuentes permeables. Oclusión del bronquio lobar inferior derecho por contenido hipodenso. Atelectasia completa del lóbulo inferior derecho. Múltiples imágenes nodulares pulmonares bilaterales de distribución centrolobulillar y de relleno alveolar confluentes de predominio peribroncovascular, especialmente en el lóbulo superior izquierdo, no presentes en radiografías recientes. Algunas imágenes nodulares pequeñas se encuentran cavitadas. También algunos pequeños focos de vidrio esmerilado peribroncovasculares y periféricos. Leve engrosamiento septal. Leve enfisema pulmonar paraseptal. Derrame pleural laminar izquierdo. Grandes vasos mediastínicos permeables y de calibre conservado. Catéter yugular derecho con extremo distal en vena cava superior. Corazón de tamaño normal. No se observa adenopatías. Nódulo calcificado tiroideo derecho de 10 mm. Sonda enteral avanzada a abdomen. Nódulo con densidad de tejido adiposo en relación al músculo de la región escapular derecha, de aproximadamente 50 mm en su eje mayor en el plano axial, con finos tabiques, bien delimitado. Esqueleto torácico sin lesiones destructivas. Secuelas de fracturas costales anteriores derechas.

Impresión:
Atelectasia lobar inferior derecha con signos de obstrucción bronquial por secreciones. Relleno alveolar y nódulos pulmonares bilaterales, posiblemente de origen inflamatorio - infeccioso. Derrame pleural laminar izquierdo. Leve enfisema pulmonar. Leves signos de congestión pulmonar. Nódulo de estirpe lipomatosa muscular en región escapular derecha, posiblemente lipoma.